HALLAZGOS: Árbol traqueo-bronquial principal permeable. Leve engrosamiento difuso de las paredes bronquiales. Foco de condensación y vidrio esmerilado el segmento superior del lóbulo inferior izquierdo, de localización peribroncovascular, mal definido, con algunas lesiones similares satélite más pequeñas. Nódulos pulmonares de distribución al azar en todos los lóbulos pulmonares, los de mayor tamaño son dos nódulos sólidos espiculados en el lóbulo superior izquierdo, de 11 y 7 mm de diámetro, en los segmentos lingular superior y anterior del lóbulo superior izquierdo (151,114, respectivamente). Banda atelectásica en el lóbulo medio. Placa pleural calcificada posterior y lateral derecha. No se observa derrame pleural ni pericárdico. No se observa linfonodos mediastínicos mayores a 10 mm. Corazón de tamaño normal. Calcificaciones parietales del arco aórtico y aorta descendente. Cambios postquirúrgicos en partes blandas en la región cervical inferior izquierda. Sin lesiones óseas de aspecto agresivo. Leve dilatación de la vía biliar extrahepática.
IMPRESIÓN: Foco de condensación y vidrio esmerilado del lóbulo inferior izquierdo, que puede ser de origen inflamatorio. Indispensable controlar. Nódulos pulmonares bilaterales, que pueden corresponder a implantes secundarios. Placa pleural calcificada derecha. Ateromatosis aórtica.